Informe de TC de tórax

Hallazgos:
Árbol tráqueo-bronquial principal permeable, con algunas secreciones traqueales. Atelectasias de los segmentos basal posterior del lóbulo inferior derecho y lingular inferior. Disminución de la atelectasia del lóbulo inferior izquierdo. No se identifica imágenes de condensación ni nódulos sospechosos. Derrame pleural izquierdo leve con de menor cuantía que en estudio previo. Derrame pleural laminar a derecha. Corazón de tamaño normal. Válvula protésica mitral. Moderado derrame pericárdico. Leve cantidad de líquido en el mediastino anterior, sin delimitarse colecciones Grandes vasos mediastínicos de calibre y trayecto normales. Calcificaciones parietales aórticas. Suturas metálicas esternales continuas. No se observa lesiones óseas traumáticas ni destructivas en los cortes visibles. Vía venosa izquierda con su extremo distal en vena cava superior.

Impresión:
Derrame pleural izquierdo asociado a atelectasia parcial del lóbulo inferior, de menor cuantía que en estudio previo. Moderado derrame pericárdico. Derrame pleural laminar derecho. Ateromatosis aórtica.